Tomografía computada de tórax

Hallazgos:
Examen técnicamente adecuado, con buena opacificación de la arteria pulmonar y sus ramas. Defectos de llene central y dilatación de las arterias pulmonares principales bilateral, de todas las arterias segmentarias y algunas subsegmentarias. Tronco de la arteria pulmonar de 29 mm de diámetro. Corazón aumentado de tamaño de forma global, con relación VD/VI > 1 sugerentes de sobrecarga ventricular derecha. Resto de los grandes vasos mediastínicos sin alteraciones. No se observan linfonodos mediastínicos aumentados de tamaño. Superficies pleurales y pericardio sin alteraciones. Árbol traqueo-bronquial principal permeable. No identifico focos de condensación, derrame pleural ni neumotórax. Nódulo de 6 mm de forma poligonal en segmento lateral del lóbulo medio, con aspecto de linfonodo intrapulmonar. Esqueleto torácico sin lesiones.

Impresión:
Tromboembolismo pulmonar agudo con signos de sobrecarga de las cavidades cardiacas derechas y leve dilatación del tronco de la arteria pulmonar.